TC de tórax
Descripción de hallazgos: Vía aérea principal permeable. Derrame pleural bilateral moderado a derecha y severo a izquierda, determinando atelectasia completa del lóbulo inferior izquierdo y de la língula. También se observa a atelectasia parcial del lóbulo inferior derecho en relación al derrame. No se observa nódulos pulmonares sospechosos. Grandes vasos mediastínicos permeables. Aumento de calibre de la aorta ascendente hasta 40 mm. Calcificaciones parietales aórticas y de troncos supraaórticos. Corazón de tamaño conservado. Calcificaciones coronarias. Leve derrame pericárdico. Linfonodo paratraqueal inferiore izquierdo de 11 mm en el eje menor. Acuñamiento de L1, con esclerosis del cuerpo vertebral.
Impresión: Derrame pleural moderado derecha y severo a izquierda. Atelectasia de língula y lóbulo inferior izquierdo y parcial del lóbulo inferior derecho. Adenopatía paratraqueal inferior izquierda. Dilatación de aorta ascendente. Ateromatosis aortocoronaria. Leve derrame pericárdico.